Hallazgos:
Árbol tráqueo-bronquial principal permeable. No se observa imágenes de condensación ni nódulos sospechosos. Atelectasia parcial del lóbulo superior izquierdo, con escasas bandas parenquimatosas y bronquiolectasias por tracción periféricas. Corazón de tamaño normal. Superficies pleurales y pericardio sin alteraciones. No se observa derrame. Grandes vasos mediastínicos de calibre normal. El tronco de la arteria pulmonar mide 26 mm. Ateromatosis aórtica. No se observa linfonodos mediastínicos mayores de 10 mm. No se observa adenopatías axilares. Cambios degenerativos en columna dorsal. No se observa lesiones óseas destructivas. Engrosamiento del plano cutáneo de la mama izquierda.

Impresión:
Cambios de aspecto postactínico en el lóbulo superior izquierdo. Ateromatosis aórtica.